Hallazgos: Vía aérea central permeable. No identifico focos de condensación ni signos de fibrosis. El nódulo sólido pericisural con broncograma aéreo del segmento superior del lóbulo inferior derecho de 6 mm (imagen 122) no presenta cambios desde 2018. Otro pequeño nódulos subsólido de 4 mm en segmento posterior del LSD (129). Superficies pleurales lisas. No identifico derrame pleural ni neumotórax. Corazón de tamaño normal. Pequeñas calcificaciones de arterias coronarias. Grandes vasos mediastínicos de trayecto y calibre normales. Ateromatosis aortocoronaria y en tronco braquiocefálico derecho calcificada. Disminución de tamaño de las adenopatías diafragmáticas anteriores derechas, la mayor mide 7 mm (previo 11 mm). No se identifican lesiones óseas. Aumento de volumen del lóbulo tiroideo derecho por nódulo hipodenso de 12 mm. Pequeñas hernias de Bochdalek y Morgagni a izquierda sin signos de complicación.
Impresión: Nódulos pulmonares derechos sin variaciones respecto a estudio previo. Ateromatosis aortocoronaria. Nódulo tiroideo derecho. Disminución de tamaño de las adenopatías diafragmáticas anteriores derechas.